Hallazgos:
Se logra adecuado contraste a nivel de arteria pulmonar y ramas segmentarias. Se observan defectos de llene sugerentes de trombos en segmento anterior y posterior del lóbulo superior derecho, arteria interlobar, segmentos medial y lateral del lóbulo medio y todos los segmentos del lóbulo inferior derecho. También se observan defectos de llene en segmento anterior y lingula del lóbulo superior izquierdo y segmento basal anteromedial del lóbulo inferior izquierdo. Arteria pulmonar a nivel de la bifurcación de calibre normal. Mide 25 mm. Cámaras cardiacas de tamaño normal, sin desviación de septo y con relación VD/VI menor a 1. Árbol tráqueo-bronquial principal permeable. Grandes vasos mediastínicos de trayecto y calibre normal. Dilatación de arterias bronquiales. Pulmones bien insuflados, relleno alveolar paracisural en segmento posterior del lóbulo superior derecho, asociado a bronquiectasias y atelectasia. Bandas atelectásicas bibasales. No se observa derrame pleural. No se observa linfonodos mediastínicos aumentados de tamaño.

Impresión:
Extenso tromboembolismo pulmonar que compromete todos los segmentos pulmonares derechos, lóbulo superior izquierdo y segmento basal anteromedial izquierdo. Bronquiectasias cicatriciales en el lóbulo superior derecho. Dilatación de arterias bronquiales